Informe de TC de tórax
Hallazgos: Tráquea y bronquios de calibre normal, permeables. No se han agregado lesiones nodulares pulmonares ni áreas de condensación. Reborde pleurales lisos. Corazón de tamaño normal. Arteria pulmonar de calibre conservado. Aorta de calibre y trayecto normales. Vena cava superior y tronco vasculares supraaórticos permeables. No se identifican adenopatías mediastínicas. Cambios postquirúrgicos mastectomía izquierda y axilares ipsilaterales. No se identifican adenopatías en la actualidad. Expansor en región pectoral izquierdo. Persisten nódulo de 4 mm sin cambios adyacente a expansor previamente descrito con contenido graso, que probablemente corresponda linfonodo. No se han agregado lesiones óseas. Foco de enostósico de 4mm en la espina escapular derecha que no ha variado respecto del control previo. No se han agregado nuevas lesiones óseas.
Impresión: Control Ca de mama izquierdo. Cambios postquirúrgicos de mastectomía izquierda y axilares ipsilaterales. No hay evidencias de compromiso metastásico por su enfermedad de base en la actualidad. Resto del examen sin variaciones significativas respecto del control tomográfico previo del 21 de febrero del 2018.